Informe de TC de tórax

Descripción de hallazgos:
Vía aérea tráqueo-bronquial principal permeable. No se observan imágenes de condensación ni nódulos sospechosos. No se observa derrame pleural ni neumotórax. Grandes vasos de calibre y trayecto conservado. Arteria tronco de la arteria pulmonar mide 25 mm. Pericardio sin alteraciones. Corazón de tamaño normal. No se observan adenopatías mediastínicas. Dos imagenes osteolíticas redondeadas en la cabeza del húmero derecho de bordes escleróticos, de aspecto no agresivo, una de 6 y otra de 3,5 mm. Imagen esclerótica en aspecto lateral del cuerpo vertebral de T9 de 5 mm sugerente de foco de enostosis.

Impresión:
Examen sin hallazgos sugerentes diseminación de su enfermedad en el tórax.